TC de tórax
Hallazgos: Árbol tráqueo-bronquial principal permeable, con algunas secreciones en el bronquio para el lóbulo inferior derecho. Engrosamiento de las paredes traqueales y bronquiales. Moderado a severo enfisema centro-lobulillar. Engrosamientos pleurales apicales bilaterales. En ambos lóbulos superiores se observa nódulos cavitarios de forma irregular, de menos de 10 mm. Impactaciones mucosas en segmentos basal posterior y lateral derecho. No se observa imágenes de condensación ni nódulos sospechoso. Pequeños nódulos centro-lobulillares en el segmento apical del lóbulo superior derecho. Corazón de tamaño normal. Grandes vasos mediastínicos de calibre y trayecto normal. No se observa linfonodos. Esqueleto torácico sin alteraciones. Asimetría renal, con riñón derecho de menor tamaño.
Impresión: Enfisema pulmonar moderado a severo, signos de bronquiolitis y cambios inflamatorios difuso de la vía aérea, y componente de histiocitosis en lóbulos superiores, caracterizado por pequeños nódulos cavitados, en espectro de patología secundaria al hábito tabáquico.